Hallazgos: Arteria pulmonar de calibre normal, hasta 2,5 cms., se observa adecuadamente opacificada a nivel del tronco y sus ramas principales, la rama inter segmentaria derecha se identifica permeable, con un muy tenue defecto lineal e irregularidad de la pared, el cual ha disminuido significativamente con respecto a examen previo. No se identifican signos de sobrecarga del ventrículo derecho. Vasos supraaórticos de calibre y configuración normal. Linfonodos mediastínicos mayores hasta 12 mms. Árbol traqueo bronquial de calibre y configuración normal, permeable. Corazón de tamaño normal. Existe moderada cantidad de derrame pleural izquierdo, asociado a atelectasias basales, de mayor cuantía a izquierda. No observo signos de neumotórax. Ascenso de hemidiafragma derecho.
Impresión diagnóstica: Resolución casi completa TEP, sin imágenes de trombos nuevos. Persiste derrame pleural izquierdo y atelectasias bi basales.